Antecedentes: Disnea. Tabaquismo suspendido.
Descripción de hallazgos: Tráquea y bronquios permeables, de calibre normal. Enfisema pulmonar centrolobulillar y paraseptal leve, mayor de los lóbulos superiores. No se observan focos de condensación ni nódulos sospechosos. Superficies pleurales normales. Aorta torácica de de trayecto y calibre conservado. Tronco de la arteria pulmonar levemente aumentada de calibre, mide 31 mm. Corazón de tamaño normal. Leve cantidad líquido pericárdico. No se observan linfonodos hiliares o mediastínicos aumentados de tamaño. Linfonodos axilares prominentes. Quistes hepáticos. No se identifican lesiones óseas.
Impresión: Enfisema pulmonar. Leve aumento de calibre del tronco de la arteria pulmonar.